Informe de TC de tórax

Hallazgos:
Tráquea y bronquios principales permeables. En el parénquima pulmonar no se observan focos de condensación ni nódulos. Superficies pleurales normales. Grandes vasos de configuración y calibre conservado. Ateromatosis aórtica. Corazón de tamaño normal. No se observa linfonodos hiliares o mediastínicos aumentados de tamaño. Adenopatías retrocrurales, confluentes. En el mediastino anterior se observa una formación quística de pared fina, de 2.4 cm. que impresiona depender del pericardio. Adenopatías cervicales posteriores derechas de hasta 1.2 cm. de diámetro menor. No se observa lesiones óseas.

Impresión:
No se observan signos sugerentes de un proceso infeccioso pulmonar. Adenopatías retrocrurales y cervicales bajas posteriores derechas. Lesión quística del mediastino anterior que impresiona depender de un receso pericárdico.